INFORME DE TC DE TÓRAX

HALLAZGOS:
Árbol traqueo-bronquial principal permeable. Condensación y atelectasia de LID y segmentos basales posterior y lateral de LII. Imagen quística pulmonar de 10 mm en LM, inespecífica. Leve derrame pleural a izquierda y moderado a derecha con densidad cercana al agua y signos de loculación a este nivel. Pericardio sin alteraciones. Corazón de tamaño normal. Calcificación valvulares mitro-aórticas. Grandes vasos mediastínicos de calibre normal. Calcificaciones parietales de aorta y troncos supra-aorticos. Linfoadenopatias mediastínicas de hasta 12 mm subcarinal y linfonodos cervicales inferiores levemente aumentados de tamaño. Nódulos en mediastino posterior bilaterales de hasta 31 mm paravertebral derecho. No se identifica lesiones óseas de aspecto agresivo. Fracturas costales bilaterales antiguas. Moderada aerobilia y nódulos hepáticos, el mayor de 43 mm en el segmento VI, con burbujas de gas en su interior. Leve ascitis. Calcificación de 4 mm renal derecha. Nódulo hiperdenso de 5 mm renal izquierdo y quistes renales derechos.

IMPRESIÓN DIAGNÓSTICA:
Moderado derrame pleural derecho con signos de loculación y leve derrame pleural izquierdo. Atelectasia de LID y segmento basales del LII. Adenopatías mediastínicas. Nódulos en mediastino posterior, posiblemente adenopatías. No es posible precisar si algunos corresponden a estructuras vasculares dilatadas en este estudio sin contraste. Ateromatosis de aorta y troncos supra-aorticos.